Informe de TC de tórax
Hallazgos: Situs solitus atrial, bronquial y abdominal. Árbol tráqueo-bronquial principal permeable. El pulmón izquierdo tiene un solo lóbulo y no se observa el bronquio para los segmentos superiores de LSI. Pulmones regularmente insuflados sin nódulos. Aumento de la densidad en vidrio esmerilado bilateral en el contexto de hipoinsuflación. Banda atelectásica segmentaria del segmento basal anteromedial izquierdo. Bandas atelectasicas en el lóbulo medio. Derrame pleural bilateral leve. No se observa linfonodos mediastínicos aumentados de tamaño. Grandes vasos mediastínicos de trayecto normal. Dilatación del tronco de la arteria pulmonar, mide 41 mm. La rama derecha mide 17 mm. El origen de la rama izquierda mide 12 x 8 mm. Corazón de tamaño normal. Derrame pericárdico moderado con engrosamiento liso de las hojas pericárdicas. La densidad del líquido alcanza hasta 35 UH. Esófago torácico dilatado Hepatomegalia.
Impresión diagnóstica: Signos de pericarditis. Bandas atelectásicas basales bilaterales mayor a izquierda Aumento de calibre de la arteria pulmonar principal y disminución leve de calibre del origen de la arteria pulmonar izquierda.